TC DE TÓRAX
DESCRIPCIÓN DE HALLAZGOS: Árbol traqueo-bronquial principal permeable. Engrosamiento de los septos interlobulillares liso, asociado a engrosamiento del intersticio axial, bilateral y difuso, asociado a algunos focos de atenuación en vidrio esmerilado. No se observa focos de condensación. Moderado derrame pleural bilateral, sin signos de organización, asociado a atelectasias parciales de los lóbulos inferiores. Quiste pulmonar de 16 mm en LID, con algunos tabiques finos. Corazón de tamaño normal. Leve a moderado derrame pericárdico. Aumento de calibre del tronco de la arteria pulmonar, mide 33 mm. Restantes vasos mediastínicos de trayecto y calibre normales. Ateromatosis aortocoronaria y de vasos supraaórticos. No se observa linfonodos mediastínicos aumentados de tamaño. Linfonodos hiliares derechos levemente aumentados de tamaño. Esqueleto torácico sin lesiones traumáticas ni destructivas, con cambios degenerativos multisegmentarios.
IMPRESIÓN DIAGNÓSTICA: Signos de edema pulmonar. Derrame pleural bilateral moderado. Leve a moderado derrame pericárdico. Ateromatosis aortocoronaria y de vasos supraaórticos. Dilatación del tronco de la arteria pulmonar.